Hallazgos: Vía aérea central permeable. Engrosamiento de las paredes bronquiales con algunas impactaciones mucosas segmentarias y subsegmentarias bilaterales. Cisuras accesoria medial del lóbulo inferior derecho. Opacidades nodulares centrolobulillares subsólidas de predominio en lóbulos superiores. Trazas de enfisema centroacinar. Pequeños nódulos sólidos subpleurales poligonales bilaterales, con características de linfonodos intrapulmonares. No se observan focos de condensación ni nódulos sospechosos. Superficies pleurales sin alteraciones. Corazón de tamaño normal. Pericardio fino. Calcificaciones coronarias. Grandes vasos mediastinicos de trayecto y calibre normal. Calcificaciones parietales en el arco aórtico. No se observa linfonodos aumentado de tamaño. Sin evidencia de lesiones óseas de aspecto agresivo. Disminución de densidad hepática.
Impresión: Bronquiolitis respiratoria y leve enfisema pulmonar asociados al hábito tabáquico. Ateromatosis artocoronaria. Esteatosis hepática.